Tomografía computada de tórax

Hallazgos:
Se logra adecuado contraste a nivel de arteria pulmonar y ramas segmentarias. No se observan defectos de llene sugerentes de trombos. Arteria pulmonar a nivel de la bifurcación aumentada de calibre, mide 33mm. Dilatación de ambas aurículas y ventrículo derecho, sin desviación de septo y con relación VD/VI menor a 1. Aorta torácica permeable y de calibre normal. La aorta ascendente mide 28mm de diámetro y la descendente torácica de 17mm. Como variante anatómica se observa origen aberrante de la arteria subclavia izquierda. Árbol tráqueo-bronquial principal permeable. Pulmones bien insuflados. Condensación atelectásica del segmento basal posterior del lóbulo inferior derecho. Engrosamiento del intersticio periférico asociado a vidrio esmerilado de distribución difusa. Imagen quística de 7mm en el segmento lateral basal lóbulo inferior derecho. Derrame pleural bilateral, moderado a derecha y leve a izquierda. Adenopatía paratraqueal inferior derecha de 14mm, con tenues calcificaciones.

Impresión diagnóstica:
Examen negativo para tromboembolismo pulmonar. Signos de edema pulmonar, con derrame pleural bilateral, mayor a derecha y condensación atelectásica de segmento basal posterior del lóbulo inferior derecho. Dilatación de ambas aurículas y ventrículo derecho, asociado a dilatación de la arteria pulmonar.